Hallazgos:
Vía aérea principal permeable. No se observa foco de condensación. Tres nódulos pulmonares de 3 mm, uno en segmento apical del lóbulo superior derecho y dos en segmento anterior del lóbulo superior izquierdo. No se observa derrame pleural. Grandes vasos mediastínicos de calibre y trayecto conservados, con algunas placas de ateroma parietales aórticas. Corazón de tamaño normal. Linfonodos mediastínicos de tamaño normal.

Impresión:
Pequeños nódulos pulmonares bilaterales de naturaleza indeterminada. Ateromatosis cálcica aórtica.